Informe de TC de tórax

Descripción de hallazgos:
Árbol traqueobronquial principal permeable. Leve engrosamiento y dilatación bronquial cilíndrica en los lóbulos superiores. Pequeño nódulo sólido de 2 mm calcificado en el segmento anteromedial del LII (imagen 271), sin cambios. No se observan otros nódulos. No se identifican focos de condensación. Leve engrosamiento pleuroparenquimatoso apical bilateral, inespecífico. No se observa derrame pleural ni neumotórax. Corazón de tamaño normal. No se observa derrame pericárdico. Grandes vasos mediastínicos de calibre normal. El tronco de la arteria pulmonar mide 21 mm. Ateromatosis calcificada de raíz aórtica, arco aórtico, vasos supraaórticos y aorta descendente. Leve dilatación de arterias bronquiales hasta 3 mm. No se observan adenopatías mediastínicas. No se observan lesiones óseas de aspecto agresivo. Pequeñas lesiones hiperdensas en el cuerpo vertebral de C7 y en el pedículo derecho de L1, compatibles con enostosis. Reservorio de quimioterapia en región infraclavicular derecha, con extremo distal en vena cava superior. Cambios quirúrgicos de esófago entero anastomosis.

Impresión diagnóstica:
Sin evidencia de diseminación torácica. Ateromatosis calcificada aórtica y de vasos supraaórticos.